Informe de TC de tórax

Descripción de hallazgos:
La aorta y la arteria pulmonar son de calibre normales. En el mediastino antero superior hay un leve engrosamiento no calcificado con densidad de partes blandas, con un espesor de unos 6 mm, seguramente residual. Corazón y vasos del mediastino de calibre y trayecto normales. Pulmones bien insuflados, sin nódulos o masas. Hemidiafragma izquierdo significativamente elevado, con fenómenos atelectasicos de la base pulmonar adyacente, sugerente de parálisis diafragmática. En relación al décimo cuerpo vertebral dorsal se ve una lesión ósea de forma irregular, esclerótica, así como otras más pequeñas en el noveno y séptimo cuerpos vertebrales.

Impresión diagnóstica:
Mínimo engrosamiento mediastínico antero superior, de aspecto residual. No se encuentra adenopatía toracica actuales. Lesiones óseas escleroticas dorsales, que se sugiere comparar con estudios previos, o eventualmente complementar estudio con RM para caracterizar.